TC DE TÓRAX

DESCRIPCIÓN DE HALLAZGOS:
Vía aérea central permeable. Parénquima pulmonar parcialmente insuflados, no se demostró masas ni nódulos pulmonares sospechosos. Opacidad focal en banda en vidrio esmerilado en la región paravertebral derecha, posiblemente fibrosis posicional. Corazón de tamaño normal, arteria pulmonar de calibre conservado. Ateroma parcialmente calcificado de los segmentos visibles de aorta torácica, cambios propios de cirugía de revascularización miocárdica. No observo adenopatías mediastínicas. En el esqueleto torácico no hay lesiones destructivas, esternotomía consolidada, alambres continuos.

IMPRESIÓN:
Ateromatosis cálcica de la aorta torácica.